Tomografía computada de tórax

Hallazgos:
Examen limitado por artefacto de movimiento respiratorio, mayor hacia las bases y adquisición en espiración. Vía aérea principal permeable. No se observa focos de condensación. Retículo subpleural bilateral de predominio basal, sin panalización ni bronquiolectasias por tracción. Nódulo calcificado de 7 mm endobronquial en el segmento anterior del lóbulo superior izquierdo, asociado a dilatación bronquial hacia distal y a una opacidad pulmonar focal sólida alargada que contacta la superficie pleural, de 20 mm, con una calcificación puntiforme distal. Derrame pleural laminar bilateral. Grandes vasos mediastínicos permeables y de calibre conservado. Placas de ateroma calcificadas parietales aórticas. Corazón de tamaño normal. Extensas calcificaciones en arterias coronarias. Engrosamiento parietal concéntrico del esófago proximal; detrás de la tráquea, a la altura de la emergencia de los troncos supraaórticos el engrosamiento se hace asimétrico, predominando en la pared posterolateral derecha del esófago, se extiende hasta el nivel del cayado de la vena ácigos, está en íntima relación con la pared posterior de la tráquea, la cual impronta suavemente hacia anterior y presenta en su espesor algunas burbujas de gas, posiblemente por ulceración, sin demostrarse categórico neumomediastino ni colecciones líquidas adyacentes. Sonda enteral avanzada a abdomen. Adenopatía paratraqueal superior izquierda de 9 mm e hiliar derecha de 12 mm. Otro linfonodos mediastínicos e hiliares izquierdos calcificados. Sin lesiones óseas de carácter agresivo. Múltiples imágenes hipodensas pequeñas en las porciones visibles del hígado, inespecíficas.

Impresión:
Engrosamiento parietal del esófago proximal de aspecto neoplásico, concordante con antecedente, con signos de ulceración. Opacidad pulmonar focal del lóbulo superior izquierdo, de naturaleza indeterminada. Signos de enfermedad pulmonar intersticial bilateral con patrón indeterminado. Derrame pleural laminar bilateral. Adenopatías mediastínica e hiliar derecha. Ateromatosis aortocoronaria.